Informe de TC de tórax

Hallazgos:
Árbol traqueo-bronquial principal permeable. Han aumentado de tamaño los nódulos en en el segmento posterior del LSD de 6 mm (medía 4 mm ,imagen 67), en el segmento basal posterior derecho, de 6 mm (medía 4 mm, imagen112), en el segmento apicoposterior del LSI, de 7 mm (medía 5 mm , imagen 63) y en el mismo segmento otro de 4 mm (medía 3 mm, imagen 64). Estabilidad en tamaño del resto de los nódulos. No han aparecido otros nódulos sospechosos. No se observan imágenes de condensación. Superficies pleurales y pericardio sin alteraciones. Corazón y grandes vasos sin variaciones. Catéter con reservorio de quimioterapia en región supraclavicular izquierda, con extremo distal en vena innominada, sin cambios. No se observan linfonodos mediastínicos aumentados de tamaño. Resto sin variaciones.

Impresión diagnóstica:
Control Ca de colon, con aumento de tamaño de algunos nódulos pulmonares, según lo descrito. Resto sin cambios.